Tomografía computada de tórax
Descripción de hallazgos: Cambios cicatriciales y granulomas calcificados en ambos lóbulos superiores, con dilatación bronquial en el lado izquierdo. También se observan granulomas calcificados en lóbulo medio e inferior izquierdo. Hay algunos focos de disminución de la densidad del parénquima, con aspecto de daño crónico en la vía aérea distal. Condensación en el segmento basal antero medial y posterior del lóbulo inferior derecho, asociado a leve derrame pleural. Discreto derrame pleural izquierdo marginal. Grandes vasos de trayecto y calibre conservado. Placas de ateromas calcificadas en la pared aórtica y en arterias coronarias. Corazón de tamaño normal. Pericardio sin alteraciones. Linfonodos mediastínicos discretamente aumentados de tamaño. Nódulo tiroideo izquierdo de 15 mm.
Impresión: Secuela de tuberculosis en los lóbulos superiores. Granulomas calcificados bilaterales. Hallazgos compatibles con neumonía basal derecha asociado a leve derrame pleural. Atereoseclerosis aórtica y de arterias coronarias.